INFORME DE TC DE TÓRAX

HALLAZGOS:
Árbol tráqueo-bronquial principal permeable. Grandes vasos mediastínicos de trayecto y calibre normal. Pulmones bien insuflados, sin imágenes de condensación. Pequeños nódulos pulmonares en lóbulo superior derecho y lóbulo medio. No se observa derrame pleural. No se observa linfonodos mediastínicos aumentados de tamaño. Corazón de tamaño normal. Tiroides levemente aumentado de tamaño.

IMPRESIÓN DIAGNÓSTICA:
Nódulos pulmonares benignos, sin variaciones desde Enero del año 2012 Bocio.